TOMOGRAFÍA COMPUTADA DE TÓRAX
DESCRIPCIÓN DE HALLAZGOS: Árbol tráqueo-bronquial principal permeable. Tubo endotraqueal bien posicionado. Grandes vasos mediastínicos de trayecto y calibre normal. Leve derrame pleural bilateral mayor a derecha, asociado a atelectasias bibasales. No se observa linfonodos mediastínicos aumentados de tamaño. Sondas enterales en esófago, con extremo distal dirigido hacia abdomen. Corazón de tamaño normal. Leve derrame pericárdico.
IMPRESIÓN: Leve derrame pleural bilateral, asociado a atelectasias pulmonares bibasales. Leve derrame pericárdico.